Tomografía computada de tórax
Descripción de hallazgos: Árbol tráqueo-bronquial principal permeable, con escasas secreciones traqueales. Pulmones sin imágenes de condensación ni nódulos. Persiste el mínimo enfisema paraseptal en lóbulos superiores. Superficies pleural y pericárdica sin alteraciones. Corazón de tamaño normal. Grandes vasos mediastinínicos de calibre normal. Aorta torácica elongada. No se observa linfonodos mediastínicos aumentados de tamaño. Esqueleto óseo sin lesiones traumáticas ni infiltrativas evidentes. Reservorio de quimioterapia pectoral derecho, con catéter cuyo extremo distal se ubica en vena cava superior.
Impresión: : Control de neoplasia de colon sin evidencias de diseminación torácica. Resto del examen sin variaciones significativas.